TOMOGRAFÍA COMPUTADA DE TÓRAX

DESCRIPCIÓN DE HALLAZGOS:
Se logra adecuado contraste a nivel de arteria pulmonar y ramas segmentarias. No se observan defectos de llene enluminales sugerentes de trombo. Arteria pulmonar de calibre normal, mide 24 mm a nivel de la bifurcación. Cámaras cardiacas de tamaño normal, sin desviación septal. Relación VD/VI menor a 1. Grandes vasos mediastínicos de trayecto y calibre normal. Linfonodos mediastínicos de tamaño normal. Árbol tráqueo-bronquial principal permeable. Pulmones bien insuflados, sin imágenes de condensación. Opacidades basales posteriores de aspecto hipoventilatorio, con bandas atelectásicas subsegmentarias. No se observa derrame pleural ni neumotórax.

IMPRESIÓN DIAGNÓSTICA:
Examen sin evidencias de tromboembolismo pulmonar.